Descripción de hallazgos:
Árbol traqueo-bronquial principal permeable. No observo imágenes de condensación ni nódulos sospechosos. Superficies pleurales y pericardio sin alteraciones. Corazón de tamaño normal. Grandes vasos mediastínicos de trayecto y calibre normales. El tronco de la arteria pulmonar mide 25 mm. Ateromatosis de la aorta ascendente. No se observan linfonodos mediastínicos aumentados de tamaño. Esqueleto torácico sin lesiones de aspecto agresivo. Cambios degenerativos de la columna dorsal.

Impresión:
Ateromatosis aórtica.